Descripción de hallazgos:
Árbol traqueo bronquial principal permeable. No se observa focos de condensación. El nódulo pulmonar sólido descrito en el segmento posterior del lóbulo superior derecho ha aumentado de tamaño, actualmente mide 12 mm (imagen 120). Han aparecido dos nuevos nódulos en el lóbulo superior derecho, uno de 5 mm (imagen 78) y otro de 11 mm (imagen 101), no evidentes en estudio previo. En el segmento basal posterior izquierdo ha aparecido un nódulo de 11 mm (imagen 262), no visible en estudio previo. No se observa derrame pleural. Corazón de tamaño normal. No se observa derrame pericárdico. Grandes vasos mediastínicos de calibre y trayecto normales. Placas de ateroma calcificadas parietales aórticas. No se observa linfonodos mediastínicos aumentados de tamaño. Esqueleto torácico sin lesiones óseas traumáticas ni destructivas evidentes. Reservorio de quimioterapia subcutáneo en región pectoral izquierda, con su extremo distal en la vena cava superior. Pequeño nódulo tiroideo derecho de 4 mm, sin cambios.

Impresión:
Aumento de tamaño del nódulo descrito en estudio previo, y aparición de nuevos nódulos pulmonares bilaterales, compatibles con implantes secundarios. Ateromatosis cálcica aórtica. Pequeño nódulo tiroideo, sin cambios.